Tomografía computada de tórax

Descripción de hallazgos:
Árbol tráqueo-bronquial principal permeable. Leve engrosamiento bronquial bilateral. Aorta de trayecto y calibre normal, con placas de ateroma calcificadas en sus paredes. Arteria pulmonar de calibre aumentado, mide 33 mm a nivel del tronco. Pulmones bien insuflados, sin imágenes de condensación. Se identifican nódulos bilaterales, todos menores de 3 mm. No se observa derrame pleural. No se observa linfonodos mediastínicos aumentados de tamaño. Cardiomegalia. Leve derrame pericárdico.

Impresión:
Sin hallazgos sugerentes de neumonía. Cardiomegalia. Nódulos bilaterales de aspecto inespecifico. Aumento de calibre de arteria pulmonar. Ateromatosis aortica.